Informe de TC de tórax

Descripción de hallazgos:
Ascenso del hemidiafragma izquierdo. Tráquea y bronquios de calibre normal, permeables. Persisten pequeños de hasta 4 mm en lóbulo superior izquierdo y lóbulo medio, sin cambios. No se han agregado lesiones nodulares pulmonares. Atelectasias subsegmentarias bilaterales. No hay evidencias de derrame pleural. Corazón de tamaño normal. Arteria pulmonar de calibre conservado. Aorta de calibre y trayecto normales. No se observa adenopatías mediastínicas. Pequeña adenopatía retrocrural de 6 mm. Ha aparecido una adenopatía axilar derecha de 16 mm. No se han agregado lesiones óseas. Leve incremento de tamaño del nódulo sólido del plano adiposo subcutáneo pectoral derecho, mide 11 mm, previo 9 mm.

Impresión diagnóstica:
Pequeños nódulos bilaterales, de naturaleza indeterminada, que no han variado respecto del control previo. Adenopatía axilar derecha y pequeña adenopatía retrocrural derecha. Leve aumento de tamaño de nódulo subcutáneo pectoral derecho.